TC de tórax

Hallazgos:
Tráquea y bronquios principales permeables. Opacidades reticulares subpleurales con discreto predominio basal asociadas a algunas bronquiectasias y bronquiolectasias por tracción. No se observa panalización como rasgo predominante, algunos quistes en la base pulmonar derecha. Esto se acompaña de un tenue patrón de atenuación en mosaico bilateral, con áreas de vidrio esmerilado y algunos lobulillos de menor densidad. No se observan imágenes de condensación. Nódulos calcificados de hasta 2 mm subpleurales derechos (imagen 145, 149, 165 y 170) e izquierdos (imagen 102, 185 y 266), benignos. No se observa nódulos sospechosos. Enfisema centrolobulillar y paraseptal leve. No se observa derrame pleural. Corazón aumentado de tamaño por crecimiento de la aurícula izquierda.Calcificaciones en válvula aórtica y en arteria coronaria izquierda, circunfleja y descendente anterior.Pericardio sin alteraciones. La arteria carótida común izquierda se origina junto con el tronco arterial braquiocefálico derecho, el resto de los grandes vasos mediastínicos siguen su trayecto usual. Ateromatosis calcificada aórtica. No se observa linfonodos mediastínicos mayores de 10 mm. No se observa lesiones óseas traumáticas ni destructivas. Nódulo tiroideo izquierdo de 12 mm. Pequeña hernia hiatal.

Impresión diagnóstica:
Enfermedad pulmonar intersticial fibrosante, sin caracteres de especificidad. Leve enfisema pulmonar. Cardiomegalia. Ateromatosis aórtica y coronaria. Nódulo tiroideo izquierdo. Pequeña hernia hiatal.